Informe de TC de tórax

Hallazgos:
Vía aérea principal permeable. No se observan focos de condensación ni derrame pleural. Cisura accesoria en el lóbulo superior derecho, como variante anatómica. Nódulo de 5 mm en el segmento apical del lóbulo superior derecho (imagen 46). Pequeño nódulo de 3 mm en el segmento medial del lóbulo medio (imagen 83) y de 5 mm en el segmento lateral del lóbulo medio (imagen 99). Nódulo de 4 mm en el segmento basal lateral del lóbulo inferior derecho (imagen 108). Nódulo de 4 mm en el segmento basal lateral del lóbulo inferior derecho (imagen 89). No se observa derrame pleural. Grandes vasos mediastínicos permeables, de calibre normal. Corazón de tamaño normal. No se observan linfonodos mediastínicos aumentados de tamaño. Esqueleto torácico sin lesiones destructivas.

Impresión diagnóstica:
Pequeños nódulos pulmonares derechos de naturaleza indeterminada.